Tomografía computada de tórax

Descripción de hallazgos:
Árbol tráqueo bronquial principal permeable. Parénquima pulmonar adecuadamente insuflado. No se observan imágenes de condensación ni nódulos sospechosos. Escaso enfisema pulmonar sin cambios. Superficie pleural y pericardio sin alteraciones. Corazón de tamaño normal. Grandes vasos mediastínicos de calibre y trayecto normales, permeables. No se observa linfonodos mediastínicos aumentados de tamaño. Esqueleto torácico sin lesiones infiltrativas evidentes.

Impresión:
Tomografía computada de tórax sin evidencias de diseminación de primario conocido.